Informe de TC de tórax

Hallazgos:
Aorta de calibre y configuración normal, mide 2.9 cm en la aorta ascendente y 2.2 cm en la aorta descendente medido a nivel de la bifurcación de la arteria pulmonar. No se observan signos de hematoma peri-aórtico o flap de disección. Artefactos de movimiento en la región sinusal. Corazón de tamaño normal, sin derrame pericárdico. No se observa linfonodos hiliares o mediastínicos aumentados de tamaño. Arteria pulmonar de calibre conservado, sin trombos en su interior. Opacidades de aspecto atelectásico basal bilateral. Esófago de morfología conservada. No se observa neumotórax ni derrame pleural. Glándulas suprarrenales normales. Cálculo renal izquierdo de 4 mm de diámetro. Quistes renales bilaterales.

Impresión diagnóstica:
Examen sin hallazgos sugerentes de disección aórtica. Bandas atelectásicas bilaterales. Litiasis renal izquierda. Quistes renales bilaterales.